TC de tórax

Descripción de hallazgos:
Se logra adecuado contraste a nivel de arteria pulmonar y ramas segmentarias. Se observa trombos en tronco anterior y rama interlobar derecha con extension a ramas del lobulo medio y lobulo inferior. Arteria pulmonar a nivel de la bifurcación de calibre normal (2,8 cm). Cámaras cardiacas de tamaño normal, sin desviación de septo y con relación VD/VI menor a 1. Focos de condensacion pulmonar bilaterales ya demostrados en examen del 1.07.2012. Presentan discreta disminución de tamaño. Árbol tráqueo-bronquial principal permeable.

Impresión:
Tromboembolía pulmonar sin signos de sobrecarga ventricular derecha